Tomografía computada de tórax
Hallazgos: Árbol traqueo-bronquial principal permeable. Tapones mucosos en los bronquios subsegmentarios en ambos lóbulos inferiores, mayor a izquierda y otro en el bronquio subsegmentario lingular superior. No se observa imágenes de condensación. No se observa nódulos sospechosos. Superficies pleurales sin alteraciones. Pericardio fino. Corazón de tamaño normal. Grandes vasos mediastínicos de trayecto y calibre conservados. Tronco de la arteria pulmonar mide 28 mm en su eje transverso, la aorta ascendente mide 30 mm en el mismo plano. Tortuosidad de los vasos supraaórticos. Ateromatosis cálcica aórtica y en vasos supraaórticos. Gran hernia hiatal con ascenso del fondo y cuerpo gástrico al tórax. Dicha hernia determina atelectasias pasiva parciales de los lóbulos inferiores No se observa linfonodos mediastínicos aumentados de tamaño. Linfonodo paratraqueal inferior derecho y subcarinales parcialmente calcificados. No se observa lesiones óseas traumáticas ni infiltrativas. Hipercifosis dorsal.
Impresión: Gran hernia hiatal con ascenso gástrico al tórax. Ateromatosis calcificada aórtica y supraórticos.